Informe de TC de tórax
Hallazgos: Árbol traqueo-bronquial principal permeable. Bandas atelectásicas bibasales. Tenue aumento del grosor del intersticio interlobulillar bilateral. No se observa foco de condensación ni nódulos pulmonares sospechosos. Mínimo derrame pleural a derecha. Leve derrame pericárdico. Corazón de tamaño normal. Grandes vasos mediastínicos de trayecto y calibre normales. No se observan linfonodos mediastínicos mayores de 10 mm de diámetro menor. Esqueleto torácico sin lesiones.
Impresión diagnóstica: Algunos signos de congestión pulmonar. Atelectasias subsegmentarias bilaterales. Mínimo derrame pleural a derecha.